TC de tórax
Descripción de hallazgos: Tráquea y bronquios principales permeables. Traqueomegalia sin cambios. Disminución de volumen del pulmón derecho y aumento de volumen del pulmón izquierdo sin cambios respecto a examen previo. Marcada alteración de la arquitectura del parénquima pulmonar caracterizada por bronquiectasias quísticas que comprometen todo pulmón derecho, gran parte del LII y en menor medida también en LSI. El parénquima correspondiente se muestra oligohemico. En el parénquima no comprometido hay pequeños focos centrolobulillares especialmente en LSI. No se observa focos de condensación. En el lóbulo superior izquierdo se observan dos nódulos calcificados de 3 mm, de aspecto benigno (imagen 109 e imagen 105). Corazón aumentado de tamaño. Presenta relación ventrículo derecho/ventrículo izquierdo mayor a uno. Desviación del mediastino a derecha sin cambios. Aorta y tronco de la arteria pulmonar de calibre conservado. Disminución de calibre de la arteria pulmonar derecha y aumento del calibre de la arteria pulmonar izquierda similar a estudio previo. En este estudio sin técnica angiográfica no se demostró tromboembolismo. Linfonodos hiliares y mediastínicos de similar aspecto y tamaño a examen previo. Esqueleto torácico sin lesiones traumáticas ni infiltrativas evidentes. Pleuras y pericardio sin cambios.
Impresión: Traqueo megalia asociado a extensas bronquiectasias y atelectasia cicatricial de predominio en pulmón derecho, sin cambios significativos a nivel del parénquima pulmonar respecto a tomografía previa. Signos de hipertensión pulmonar, y sobrecarga del VD.